INFORME DE TC DE TÓRAX
HALLAZGOS: Traquea y bronquios principales permeables. Áreas de atenuación en vidrio esmerilado en ambos campos pulmonares, combinadas con densidades centrolobulillares, imágenes de enfisema y algunas formaciones quísticas. Nódulo sólido de 13 mm en el segmento basal lateral del lóbulo inferior izquierdo , periférico yuxtadiafragmático. Nódulo sólido de 6 mm de diámetro en el segmento basal posterior del lóbulo inferior derecho. Nódulo fusiforme de 5 mm adosado a la cisura mayor derecha, con aspecto de linfonodo intrapulmonar. Dos nodulos poligonales de 5 mm en el segmento basal lateral del lóbulo inferior derecho, con aspecto de linfonodos intrapulmonares. Linfonodos mediastínicos menores de 10 mm de diámetro en el eje menor. Corazón de tamaño normal, Hernia hiatal.
IMPRESIÓN: Enfisema pulmonar y signos de enfermedad pulmonar intersticial asociada a tabaco. Nódulos pulmonares de naturaleza indeterminada, el de mayor tamaño yuxtafrénico izquierdo.